INFORME DE TC DE TÓRAX

HALLAZGOS:
Vía aérea principal permeable. Leve enfisema paraseptal en lóbulos superiores. Opacidades reticulares de distribución predominante periférica y en menor magnitud, peribroncovasculares, sin evidente gradiente ápico-basal, asociadas bronquiectasias y bronquiolectasias por tracción bilaterales, que no han variado significativamente respecto a estudio previo. Estabilidad del las imágenes quísticas subpleurales en segmentos basales posteriores de los lóbulos inferiores. No se observan focos de condensación ni nódulos sospechosos. No se aprecia derrame pleural ni pericárdico. Corazón de tamaño normal. Cambios postquirúrgicos de revascularización miocárdica con puentes Ao- CD y LIMA - DA. Calcificaciones coronarias. Dos alambres metálicos de esternotomía en línea media. Grandes vasos mediastínicos de calibre normal. Calcificaciones en aorta y troncos supraaórticos. No se observan linfonodos mayores de 10 mm. No se identifican lesiones óseas de aspecto agresivo. Foco de enostosis de 5 mm en el aspecto ántero-lateral de la cuarta costilla derecha, sin cambios. Tiroides aumentada de tamaño.

IMPRESIÓN DIAGNÓSTICA:
Estabilidad de la enfermedad pulmonar intersticial con elementos de fibrosis, de patrón no consistente con UIP. Considerar enfermedad pulmonar difusa asociada a colagenopatía. Leve enfisema pulmonar. Enferme ateromatosa coronaria. Ateromatosis aórtica y supraaórtica. Bocio difuso.